TC de tórax
Descripción de hallazgos: Vía aérea principal permeable. No se observa focos de condensación ni nódulos pulmonares sospechosos. Tampoco áreas de vidrio esmerilado ni derrame pleural. Nódulos pequeños calcificados en el lóbulo superior derecho, benignos. Cisura accesoria en el lóbulo superior izquierdo, como variante anatómica. Grandes vasos mediastínicos de calibre normal. Corazón de tamaño normal. No se observa derrame pericárdico. Tampoco se observa adenopatías. Sin lesiones óseas de carácter agresivo.
Impresión: Sin hallazgos patológicos.